TC DE TÓRAX
HALLAZGOS: Tráquea y bronquios principales permeables. No se observan focos de condensación ni nódulos sospechosos. Superficies pleurales y pericardio sin alteraciones. Corazón de tamaño normal. Grandes vasos mediastínicos de trayecto y calibre normales No se observa adenopatías mediastínicas. Esqueleto torácico sin infiltrativas evidentes. Pequeña hernia diafragmática posterior izquierda, sin cambios. Reservorio de quimioterapia en región pectoral derecha, con catéter con extremo distal en vena cava superior.
IMPRESIÓN: Examen sin hallazgos sugerentes de diseminación en el tórax.